Tomografía computada de tórax
Hallazgos: Árbol tráqueo-bronquial principal permeable. Arteria pulmonar de calibre en el limite normal superior. Placas calcificadas en las paredes aorticas. Linfonodos mediastínicos paratraqueales de tamaño dentro de rangos normales. Pulmones bien insuflados, sin sombras de condensación. Pequeño nodulo calcificado de 3 mm en el segmento basal lateral del lobulo inferior derecho. No se observa derrame pleural. Corazón de tamaño normal. Imágenes nodulares de densidad calcica en el lumen de la vesicular biliar.
Impresión diagnóstica: Ateromatosis calcica aortica. Pequeño nódulo pulmonar calcificado compatible con granuloma residual. Colelitiasis.